Hallazgos: Defecto de llene endovascular en la rama segmentaria anterior del lóbulo superior derecho, compatible con trombo. Foco de condensación y vidrio esmerilado de densidad heterogénea, de base pleural, ubicada en el segmento anterior del lóbulo superior derecho, no visible en estudio anterior. Opacidad pulmonar alargada periférica en segmento superior del lóbulo inferior derecho que se corresponden con zonas de infarto antiguo. Aumento del diámetro del tronco de la arteria pulmonar, que alcanza 32mm. Relación VD/VI < 1 en rangos normales. Hipertrofia del VD. Vía aérea principal permeable. No se aprecia derrame pleural ni neumotórax. Grandes vasos mediastínicos de calibre y trayecto conservado, con placas de ateroma parietales aórticas. Corazón aumentado de tamaño a expensas principalmente del VI. Calcificaciones en arterias coronarias. Linfonodos mediastínicos paratraqueales superiores derechos de hasta 11 mm.
Impresión: Signos compatibles con tromboembolismo de rama segmentaria del lóbulo superior derecho y foco de condensación subyacente, que dada sus características es compatible con infarto pulmonar/hemorragia. Secuelas de infarto antiguo en el lóbulo inferior derecho. Hallazgos sugerentes de hipertensión pulmonar. Cardiomegalia. Ateromatosis aorto-coronaria. Linfonodos mediastínicos aumentados de tamaño.